Tomografía computada de tórax

Hallazgos:
Artefacto de movimiento respiratorio que limita la interpretación de las imágenes. Árbol traqueo-bronquial principal permeable. Contenido de aspecto mucoso en los bronquios fuentes y de los segmentos basales posteriores. Foco de relleno alveolar en el segmento apico-posterior del LSI. Focos de vidrio esmerilado asociado a engrosamiento septal liso peribroncovasculares en los lóbulos superiores y lóbulo medio. No se identifica nódulos pulmonares sospechosos. Derrame pleural bibasal de leve cuantía asociado a atelectasias pasivas. Corazón de tamaño levemente aumentado a expensas de ambas aurículas. Leve derrame pericárdico. Grandes vasos mediastínicos permeables. Ateromatosis aórtica. Tronco de la arteria pulmonar mide 29 mm. No se observa linfonodos mediastínicos aumentados de tamaño. Linfonodos subaórtico de 8 mm. Algunos linfonodos calcificados paratraqueales derechos. Esqueleto torácico sin lesiones traumáticas ni infiltrativas evidentes. Cambios degenerativos en columna dorsolumbar y de ambas articulaciones glenohumerales mayor a derecha. Pequeños nódulos tiroideos hipodensos bilaterales.

Impresión diagnóstica:
Foco de condensación del LSI y focos de vidrio esmerilado bilaterales, que pueden ser origen inflamatorio. Derrame pleural bibasal leve. Cardiomegalia. Ateromatosis aórtica.